TC de tórax

Descripción de hallazgos:
Vía aérea principal permeable. No se observa focos de condensación. Nódulo de 5 mm en el segmento superior del lóbulo inferior derecho (imagen 238), sin cambios. Otros pequeños nódulos derechos periféricos, que impresionan corresponder a impactaciones mucosas. No se observa derrame pleural. Grandes vasos mediastínicos permeables y de calibre normal. Corazón de tamaño normal. No se observa derrame pericárdico. Linfonodos mediastínicos de tamaño normal. Leve aumento difuso de tamaño de la glándula tiroides. Esqueleto torácico sin lesiones destructivas.

Impresión:
Pequeño nódulo pulmonar del lóbulo inferior derecho, estable. Bocio leve.